INFORME DE TC DE TÓRAX

HALLAZGOS:
Tráquea y bronquios permeables, de calibre conservado. Han regresado los focos de condensación visualizados en tomografía anterior. En el segmento ápico - posterior del lóbulo superior izquierdo se observa un foco de aumento de atenuación en vidrio esmerilado y relleno alveolar, peribronquial. No se observa derrame pleural. Grandes vasos del mediastino y corazón, sin cambios. Linfonodos hiliares y mediastínicos de tamaño normal.

IMPRESIÓN:
Regresión de los focos de neumonía presentes en estudio de Enero. Foco de relleno alveolar y vidrio esmerilado peribronquial en el lóbulo superior izquierdo de aspecto inflamatorio, inespecífico.